TC de tórax

Descripción de hallazgos:
Vía aérea principal permeable. Pulmones hipoinsuflados. No se identifican imágenes de condensación ni nódulos sospechosos. No se identifica derrame pleural ni neumotórax. Corazón de tamaño normal. No se identifica derrame pericárdico. Grandes vasos mediastínicos de calibre normal. Como variante anatómica la carótida izquierda se origina en el tronco arterial braquiocefálico derecho. Los linfonodos mediastinicos en control de hasta 9 mm, no presentan variaciones significativas de tamaño respecto al estudio previo. No se identifica lesiones óseas traumáticas ni destructivas.

Impresión:
Examen sin evidencias de recidiva torácica de su enfermedad de base.